Informe de TC de tórax

Antecedentes clínicos:
Se gástrico etapa 4.

Descripción de hallazgos:
Tráquea y bronquios principales permeables. Estructuras vasculares mediastínicas de trayecto y calibre normal. Corazón de tamaño normal. Pericardio fino. No se observa linfonodos mediastínicos aumentado de tamaño. Pequeño nódulo del lóbulo superior izquierdo sin cambios (imagen 75). El nódulo subpleural del segmento superior del lóbulo inferior derecho descrito en examen previo ya no es visible. No se observa derrame pleural.

Impresión:
Pequeño nódulo pulmonar izquierdo estable.